Informe de TC de tórax
Hallazgos: Árbol traqueo-bronquial principal permeable. Múltiples nódulos pulmonares con densidad de partes blandas y de distribución aleatoria, presentan mayor tamaño que estudio anterior. A modo de ejemplo, un nódulo del segmento medial del lóbulo medio (imagen 80) aumentó de 3,5 a 8 mm; un nódulo adyacente las estructuras vasculares del segmento basal posterior del lóbulo inferior derecho aumentó de 7 a 8 mm (imagen 100); un nódulo subpleural basal posterior del lóbulo inferior derecho aumentó de 5 a 8 mm (imagen 125) y un nódulo de la língula aumentó de 3 a 5 mm (imagen 96). No observo imágenes de condensación. Superficies pleurales sin alteraciones. Masa de partes blandas de bordes bien delimitados del espacio prevascular del mediastino anterior, que contacta la pared anterior del pericardio, con realce heterogéneo y que presenta plano de clivaje adiposo con respecto al tronco de la arteria pulmonar y pared anterior del tórax. Esta masa mide aproximadamente 28 x 36 mm (medía 27 x 37 mm). Corazón de tamaño normal. Grandes vasos mediastínicos de trayecto y calibre normales. Como variante anatómica se observa origen común de tronco braquiocefálico y arteria carótida izquierda. No se observan linfonodos mediastínicos aumentados de tamaño. Esqueleto torácico sin lesiones traumáticas ni infiltrativas evidentes. Reservorio de quimioterapia sobre el músculo pectoral mayor derecho y catéter con extremo distal en vena cava superior.
Impresión: Masa mediastínica anterior estable en tamaño. Nódulos pulmonares bilaterales con leve aumento de tamaño con respecto a estudio previo.